Descripción de hallazgos:
Árbol tráqueo-bronquial principal permeable. No se observa imágenes de condensación ni nódulos sospechosos. ñPersiste pequeño nódulo de 2 mm periférico en el segmento apical de lóbulo superior derecho, sin cambios. Superficies pleurales y pericardio sin alteraciones. No se observa derrame. Aumento de tamaño de los cambios fibróticos periosteofíticos del lóbulo inferior derecho, donde se ha constituido una opacidad focal de 22 mm en el segmento basal posterior. Corazón de tamaño normal. Grandes vasos mediastínicos de calibre y trayecto conservados. Placas de ateroma parcialmente calcificadas aórticas en troncos supraaórticos. No se observa linfonodos mediastínicos aumentados de tamaño. Pequeña hernia hiatal por deslizamiento, sin cambios. Bocio multinodular, de mayor tamaño respecto a estudio previo. No se observa lesiones óseas destructivas.

Impresión:
Opacidad pulmonar focal en el lóbulo inferior derecho, de naturaleza indeterminada, de mayor tamaño que en examen previo. Ateromatosis aórtica y de troncos supraaórticos. Bocio nodular.